HALLAZGOS:
Tráquea y bronquios principales permeables. Estructuras vasculares mediastínicas de trayecto y calibre normales. No se observa linfonodos mediastínicos aumentados de tamaño. No se observa focos de condensación ni nódulos pulmonares sospechosos. Pequeño quiste de paredes finas y con contenido aéreo en el segmento basal posterior del lóbulo inferior izquierdo de aproximadamente 12 mm de diámetro. No se observa derrame pleural.

IMPRESIÓN DIAGNÓSTICA:
Pequeño quiste de contenido aéreo en el lóbulo inferior izquierdo de aspecto específico.